Informe de TC de tórax
Antecedentes: Densidad mama izquierda. Quimioterapia medio adyuvante.
Hallazgos: Tráquea y bronquios permeables, de calibre normal. Parénquima pulmonar sin focos de condensación ni nódulos sospechosos. Superficies pleurales normales, sin derrame. Aorta torácica de trayecto y calibre normal. Tronco de arteria pulmonar de calibre conservado. Corazón de tamaño normal. No se observan linfonodos hiliares o mediastínicos aumentados de tamaño. Linfonodo axilar izquierdo levemente aumentado de tamaño levemente, mide en 7 mm en el eje menor. Aumento de volumen de la mama izquierda, aumento de grosor del plano cutáneo y nódulo tenuemente hiperdenso, mal delimitados en cuadrantes externos, de hasta 22 mm, que deben corresponder a la lesión neoplásica conocida.
Impresión: Nódulo de mama izquierda. No se observan hallazgos sugerentes diseminación intratorácica de su enfermedad.